Tomografía computada de tórax

Descripción de hallazgos:
Examen limitado por artefacto de movimiento. Árbol traqueo-bronquial principal permeable. Tubo traqueal con extremo distal a 30 mm de la carina. Atelectasias del LII y parcial del LID. Moderado derrame pleural bilateral sin signos de loculación. Pericardio sin alteraciones. Corazón de tamaño normal. Grandes vasos mediastínicos de trayecto normal. Líneas venosas centrales yugulares internas a derecha con sus extremos distales en vena yugular y en aurícula derechas. Discreto enfisema de partes blandas adyacente a la misma vena yugular interna. No se observa linfonodos mediastínicos aumentados de tamaño. Esqueleto torácico sin lesiones traumáticas evidentes. Imagen nodular con densidad de partes blandas de 8 mm que determina destrucción de la cortical interna del cuarto arco costal anterior izquierdo. Sonda enteral avanzada con extremo distal en cuerpo gástrico. Escasas burbujas de gas en el mediastino anterior inferior.

Impresión diagnóstica:
Derrame pleural bilateral y atelectasia de los lóbulos inferiores. Nódulo de partes blandas del cuarto arco costal anterior izquierdo, inespecífico.